TC de tórax

Hallazgos:
Meningococcemia. Se cuenta con tomografía del 3 de junio de 2019. Hallazgos. Vía aérea principal permeable. Secreciones en el lumen de la tráquea. Tubo traqueal con extremo distal a 24 mm de la carina. Moderado derrame pleural bilateral, con densidad de agua, sin signos organización, significativamente mayor que en examen previo. No se observa neumotórax. Atelectasia de gran parte de los lóbulos inferiores. No se observa focos de condensación en las restantes porciones de parénquima. Grandes vasos mediastínicos permeables y de calibre conservado. Corazón con dilatación de VI. No se observa derrame pericárdico. Sonda enteral avanzada a abdomen. No se identificaron adenopatías. Pequeñas imágenes hipodensas tiroideas bilaterales. Sin lesiones óseas de carácter agresivo. Catéteres centrales derechos con extremos en vena cava superior.